Hallazgos:
Traquea y bronquios permeables y de calibre normal. Parénquima pulmonar de estructura conservada, sin nódulos. La aorta ascendente mide 42 mm y la descendente 30 mm. El tronco de la arteria pulmonar principal mide 29 mm. Ventrículo izquierdo prominente. Linfonodos mediastínicos normales.

Impresión:
Sin evidencias de diseminación secundaria intratorácica. Corazón aumentado de tamaño a expensas del ventrículo izquierdo. Leve dilatación de aorta ascendente.